Informe de TC de tórax

Descripción de hallazgos:
Examen técnicamente limitado por artefacto de movimiento. Árbol traqueo-bronquial principal permeable. Pulmones sin imágenes de condensación. Grandes vasos mediastínicos sin alteraciones. Linfonodos mediastínicos de tamaño normal. Corazón de tamaño normal

Impresión diagnóstica:
Examen sin hallazgos patológicos visibles en estas condiciones..